Informe de TC de tórax

Hallazgos:
Arteria pulmonar permeable y de calibre normal. No se identifican signos de tromboembolismo pulmonar. Aorta de calibre normal, con placas de ateroma marginales asociada a estenosis menores de 10%. Corazón de tamaño conservado. No se observa derrame pericárdico. Pulmones adecuadamente expandidos, sin imágenes de condensación ni nódulos. Tráquea y bronquios principales permeables y de calibre normal. No se observa derrame pleural. No identifico lesiones óseas.

Impresión:
Sin signos de tromboembolismo pulmonar. Ateromatosis aórtica marginal.